Tomografía computada de tórax

Hallazgos:
Tráquea y bronquios principales permeables. Pulmones adecuadamente insuflados. Sin focos de condensación, ni signos de enfermedad pulmonar intersticial. Dos nódulos pulmonares en el segmento superior izquierdo de 2 mm (imagen 240) y 6 mm (imagen 245). Nódulo densamente calcificado de 10 mm en lóbulo inferior izquierdo. Pequeños quistes pulmonares de paredes muy finas en lóbulos inferiores que pueden corresponder a manifestación de mínimo enfisema. Finas atelectasias bibasales subsegmentarias. Pleura y pericardio sin alteraciones. Corazón de tamaño normal. Grandes vasos mediastínicos de calibre y trayecto normales. Linfonodos mediastínicos e hiliares de tamaño normal. Tres linfonodos mediastínicos con calcificaciones gruesas. Sin lesiones óseas destructivas.

Impresión:
Dos nódulos pulmonares de hasta 6 mm a izquierda, de naturaleza indeterminada. Mínimo enfisema pulmonar.